Informe de TC de tórax
Hallazgos: Árbol tráqueo-bronquial principal permeable. Grandes vasos mediastínicos de trayecto y calibre normal. Nódulo de 3,7 mm en el segmento apicoposterior del LSI. Nódulo de 3,5 mm en el segmento basal lateral del LII. Nodulo de 2,6 mm rn en el segmento basal lateral del LII. Nodulo de 4 mm en el segmento basal lateral del LID Nodulo de 3,2 mm en el segmento anterior del LSD. No se observa derrame pleural. No se observa linfonodos mediastínicos aumentados de tamaño. Corazón de tamaño normal.
Impresión diagnóstica: Pequeños nódulos pulmonares de naturaleza indeterminada.